Informe de TC de tórax

Descripción de hallazgos:
Tráquea y bronquios principales permeables y de calibre normal. Nódulo de 3 mm en el segmento ápico-posterior del lóbulo superior derecho. Nódulo de 2 mm en el segmento posterior de este mismo lóbulo. Nódulo de 5 mm. en el segmento lateral del lóbulo medio. No se observan focos de condensación ni signos de enfermedad intersticial. Grandes vasos de calibre normal. Ateromatosis aórtica. Calcificaciones en el anillo de la válvula mitral y el anillo de los velos aórticos. Pequeña hernia hiatal. Cambios degenerativos de columna dorsal. Marcados cambios degenerativos en articulaciones glenohumerales. Se sugiere estudiar dirigidamente si clínicamente se justifica. Placa pleural derecha calcificada.

Impresión:
Pequeños nódulos pulmonares de aspecto tomográfico indeterminado en el pulmón derecho. Placa pleural calcificada. Ateromatosis aórtica. Calcificaciones del anillo valvular mitral y aórtico. Pequeña hernia hiatal.